Tomografía computada de tórax
Hallazgos: Examen técnicamente adecuado, con buena opacificación de la arteria pulmonar y sus ramas. No se observan defectos de llene en el árbol arterial pulmonar compatibles con trombos. Tronco de la arteria pulmonar de 24 mm de diámetro. Cámaras cardiacas de tamaño conservado, con relación VD/VI < 1. Calcificaciones en vasos coronarios. Grandes vasos mediastínicos de calibre y trayecto normales. Discretas placas ateromatosas calcificadas aórticas. No se observan linfonodos mediastínicos aumentados de tamaño. Superficies pleurales y pericardio sin alteraciones. Árbol traqueo-bronquial principal permeable. Leve engrosamiento de bronquial distal con algunas imágenes de impactación mucosa. Persisten las opacidades en vidrio esmerilado parcheadas, de distribución periférica, asimétrica y bilateral, con compromiso de lóbulos inferiores, lóbulo medio. También persiste el pequeño foco de condensación en el segmento posterior del lóbulo superior derecho. No Han aparecido nuevos focos de condensación. No se observa derrame pleural . Pericardio sin alteraciones. No se observan adenopatías mediastínicas. Linfonodo hiliar derecho de 10 mm, sin cambios. Resto del examen sin cambios.
Impresión: Examen sin evidencias de tromboembolismo pulmonar. Persistencia de las opacidades en vidrio esmerilado y pequeño foco de condensación , de aspecto inflamatorio -infeccioso.